TC de tórax

Descripción de hallazgos:
Árbol tráqueo-bronquial principal permeable. No se observa focos de condensación. No se observa otros nódulos mayores de 4 mm. Escasas opacidades reticulares subpleurales en bases pulmonares, inespecíficas y sin variación respecto estudio previo. No se observa derrame pleural. Pericardio sin alteraciones. Corazón de tamaño normal. Grandes vasos mediastínicos de calibre y trayecto normales. No se identifica linfonodos mediastínicos aumentados de tamaño. Esqueleto óseo torácico sin lesiones infiltrativas ni destructiva evidentes. Se ha retirado el reservorio de quimioterapia.

Impresión:
Examen sin evidencia de diseminación torácica. Escasas opacidades reticulares en bases pulmonares, inespecíficas y sin cambios.